Informe de TC de tórax
Hallazgos: Obs cáncer renal, etapificación. Hallazgos. Vía aérea principal permeable. Engrosamiento de las paredes bronquiales central. Secreciones en la tráquea. No se observa focos de condensación ni nódulos pulmonares. Bandas parenquimatosas bibasales. Grandes vasos mediastínicos de calibre normal. Corazón de tamaño normal, con calcificaciones en arterias coronarias. Leve cantidad de líquido pericárdico. No se observa derrame pleural. Calcificación puntiforme pleural basal derecha. Linfonodos mediastínicos e hiliares de tamaño normal. Múltiples imágenes hipodensas en cuerpos vertebrales, esternón, escápulas y algunos arcos costales izquierdos, la de mayor tamaño en el cuerpo vertebral D5..
Impresión: Lesiones osteolíticas torácicas, inespecíficas, que se sugiere estudiar en forma dirigida. Ateromatosis coronaria.